Hallazgos:
Árbol tráqueo-bronquial principal permeable. Grandes vasos mediastínicos de trayecto normal. Importante dilatación de ambas ramas de la arteria pulmonar. Pulmones hipoinsuflados con áreas bilaterales de vidrio esmerilado difuso. Ha aumentado el derrame pleural en forma bilateral extendiendose, el derecho por la cisura mayor y el izquierdo con lobulaciones. Esto se asocia a atelectasia de todos los segmentos basales del lóbulo inferior derecho y segmentaria del izquierdo. Ha aumentado el engrosamiento intersticial axial. Escaso enfisema centroacinar y paraseptal, que se evidencia mejor en lóbulos superiores. Linfonodos mediastinicos discretamente aumentados de tamano, sin cambios. Cardiomegalia. Ateromatosis calcica aortica y coronaria.

Impresión:
Derrame pleural bilateral que ha aumentado respecto a estudio anterior. Signos de congestion pulmonar Cardiomegalia. Dilatacion de las ramas de la arteria pulmonar, lo que puede traducir hipertension pulmonar/ Enfisema paraseptal y centroacinar.